Tomografía computada de tórax

Hallazgos:
Árbol traqueo-bronquial principal permeable. No se identifican imágenes de condensación ni nódulos sospechosos mayores 5 mm. Leve engrosamiento de las paredes bronquiales con contenido probablemente mucoso con areas de impactación distal. Atelectasias subsegmentarias del lóbulo inferior izquierdo y lóbulo medio. Superficies pleurales y pericardio sin alteraciones. Corazón de tamaño normal. Grandes vasos mediastínicos de trayecto y calibre normales. No se observan linfonodos mediastínicos aumentados de tamaño. Esqueleto torácico sin lesiones traumáticas ni infiltrativas evidentes.

Impresión diagnóstica:
Leve engrosamiento de las paredes de los bronquios segmentarios con contenido mucoso de probable origen inflamatorio - Infeccioso. Imagen atípica para infección Covid19